TC de tórax
Hallazgos: Vía aérea principal permeable. No se observa focos de condensación. Enfisema paraseptal de predominio en lóbulos superiores. Opacidad pulmonar focal alargada de 10 mm en lóbulo medio. Algunos nódulos pulmonares bilaterales, la mayoría periféricos de hasta 5 mm. Fenómenos atelectásicos en lóbulo medio y lóbulos inferiores. No se observa derrame pleural. Ascenso del hemidiafragma derecho. Grandes vasos mediastínicos de calibre conservado. La raíz de la aorta no muestra placas ateromatosas calcificadas. Finas calcificaciones a nivel del plano valvular aórtico. Corazón de tamaño normal. Calcificación en arterias coronarias. Linfonodos mediastínicos de tamaño normal. Aumento de tamaño del hígado, con disminución de su densidad, especialmente en el lóbulo derecho. Algunas placas de ateromas calcificadas en la aorta descendente.
Impresión: Enfisema pulmonar. Opacidad focal del lóbulo medio y nódulos pulmonares bilaterales de naturaleza indeterminada, que con mayor probabilidad corresponden a hallazgos benignos. Se sugiere controlar. Ateromatosis cálcica de arterias coronarias y de aorta descendente. Leve hepatomegalia y signos de infiltración grasa hepática.